TC de tórax

Hallazgos:
Tráquea y bronquios principales permeables. Finas opacidades atelectásicas en el lóbulo medio de la língula. No hay evidente nódulos pulmonares, masas ni áreas de condensación. En el mediastino no se ve adenopatía. Aorta y arteria pulmonar de calibre normal. Corazón de tamaño conservado. Leve cantidad de líquido pericárdico. Adenopatías paracardiacas pequeñas